TC de tórax
Hallazgos: Árbol tráqueo-bronquial principal permeable. Grandes vasos mediastínicos de trayecto y calibre normal Persiste disminución de volumen de segmentos mediales del lóbulo superior derecho, compatible con cambios postradioterapia. Fenómenos atelectasicos bibasales, asociados a ascenso de cúpula diafragmática izquierda, sin variación. Nódulo alargado no calcificado de 9 mm en el plano cisural mayor derecho. (En examen previo media 5 mm.) Nódulo calcificado de 4 mm. en el LSI, sin cambios. No se observa derrame pleural. No se observa linfonodos mediastínicos aumentados de tamaño. Corazón de tamaño normal. Alambres de esternotomía, indemnes.
Impresión: Control de tumor timico operado. Nódulo cisural derecho, de mayor tamaño en comparación a examen previo. Parálisis diafragmática izquierda, sin cambios significativos.